TC DE TÓRAX
HALLAZGOS: Vía aérea central permeable. Pulmones poco insuflados, escasa opacidades lineales periféricas no específicas. Nódulo periférico de base pleural en lóbulos inferiores consistentes con linfonodos intrapulmonares. No se evidencia foco de condensación. Corazón aumentado de tamaño. Calcificación severa de las arterias coronarias. Arteria pulmonar de 35 mm. No observo derrame pleural ni pericárdico. Presencia de pequeñas varices esofágicas inferiores. Vía venosa central subclavia derecha con extremo en vena cava superior.
IMPRESIÓN: Cardiomegalia. Ateromatosis aortocoronaria. Signos de hipertensión pulmonar. Varices esofágicas.